Tomografía computada de tórax

Hallazgos:
Árbol tráqueo bronquial principal permeable. Nódulos pulmonares de hasta 3 mm (4), el mayor en el segmento anterior del lóbulo superior derecho (im 56). No se observa focos de condensación. Tenue enfisema pulmonar. Superficies pleurales y pericardio sin alteraciones. Corazón de tamaño normal. Grandes vasos mediastínicos de calibre y trayecto conservados. No se observa linfonodos hiliares ni mediastínicos mayores a 10 mm. No se observa lesiones óseas destructivas. Tiroides algo heterogénea, con pequeños nódulos de hasta 6 mm, algunos calcificaciones.

Impresión diagnóstica:
Pequeños nódulos pulmonares derechos de naturaleza indeterminada. Mínimo enfisema pulmonar.